Informe de TC de tórax
Hallazgos: Vía aérea principal permeable. No se observa imágenes de condensación. Pequeños nódulos pulmonares subpleurales de hasta 4 mm. Nódulo pulmonar basal posterior izquierdo de 4 mm. Nódulo calcificado de 3 mm basal posterior izquierdo, benigno. Leve engrosamiento septal y del intersticio axial bilateral, asociado a áreas de tenue atenuación en vidrio esmerilado bilaterales. No se observa derrame pleurall ni neumotórax. Aorta torácica de calibre normal, con algunas placas de ateromas parciamente calcificadas parietales. Aneurisma de la aorta abdominal, con endoprótesis en su lumen. Tronco de la arteria pulmonar mide 30 mm. Corazón aumentado de tamaño. Calcificaciones en arterias coronarias. Linfonodos mediastínicos de hasta 10 mm.
Impresión: Signos de congestión pulmonar leve. Nódulos pulmonares bilaterales de naturaleza indeterminada. Ateromatosis cálcica aórticas y de arterias coronarias. Aneurisma de aorta abdominal con endoprotesis en su lumen.